Hallazgos:
Vía aérea principal permeable. Algunas bronquiectasias bilaterales. Enfermedad pulmonar difusa caracterizada por bronquiectasias y bronquiolectasias por tracción periféricas en lóbulos superiores, língula y lóbulos inferiores, mayor a derecha, con algunos focos de panalización, retículo y vidrio esmerilado, que han permanecido estables en extensión y distribución. Foco de condensación del segmento medial del lóbulo medio. No se observa nódulos de carácter sospechoso ni derrame pleural. Grandes vasos mediastínicos de calibre normal. Calcificaciones parietales en el origen de los troncos supraaórticos y aorta descendente abdominal. Corazón de tamaño normal. Calcificaciones coronarias. No se observa derrame pericárdico. No se identifica adenopatías. Algunos linfonodos mediastínicos calcificados. Secuelas de fracturas costales posteriores derechas. No se observa lesiones óseas de carácter agresivo. Pequeña hernia hiatal por deslizamiento. Leve aumento difuso de tamaño de la glándula tiroides.

Impresión:
Enfermedad pulmonar difusa fibrosante, concordante con diagnóstico de referencia, estable. Foco de condensación del lóbulo medio, que puede corresponder a neumonía. Ateromatosis aortocoronaria. Pequeña hernia hiatal. Bocio difuso leve.